INFORME DE TC DE TÓRAX

HALLAZGOS:
Tráquea y bronquios principales permeables. En el parénquima pulmonar no se observan nódulos ni signos de enfermedad intersticial. Grandes vasos de configuración y calibre conservado. Ateromatosis aórtica. Corazón de tamaño normal. Linfonodos hiliares y mediastínicos de tamaño conservado. No se observan adenopatías en las regiones axilares ni cervicales. Nódulo tiroideo derecho de 5 mm.

IMPRESIÓN:
Examen sin hallazgos diseminación secundaria intra torácica.